Descripción de hallazgos: Vía aérea principal permeable. Engrosamiento de las paredes bronquiales leve. No se observa focos de condensación. Nódulos sólidos de 5 mm en los segmentos anterior del lóbulo superior izquierdo y lateral del lóbulo medio (imagen 137 y 90). No se observa nódulos sospechosos. Nódulo calcificado en el segmento apicoposterior de lóbulo superior izquierdo, benigno. Superficie pleural lisa, no se observa derrame. Grandes vasos mediastínicos permeables y de calibre normal. Corazón de tamaño normal, no se observa derrame pericárdico. Linfonodos mediastínicos e hiliares de tamaño normal. Pequeño nódulo hipodenso tiroideo izquierdo. En las partes blandas de la región supraclavicular derecha se observa una lesión ovalada, bien delimitada, con densidad de líquido, que mide aproximadamente 83 x 32 mm, que desplaza las estructuras vasculares adyacentes, sin embargo vías. No se observa alteración de los planos circundante.
Impresión: Lesión quística de partes blandas supraclavicular derecha, de aspecto no agresivo.